Hallazgos:
Árbol traqueo-bronquial principal permeable, con algunas secreciones mucosas. No se observa focos de condensación. Múltiples nódulos sólidos pulmonares de distribución aleatoria y de distinto tamaño, en mayor número localizados en ambos lóbulos inferiores. Los nódulos sólidos de mayor tamaño, en el segmento basal lateral del lóbulo inferior derecho, uno subpleural de 7 mm y otro de 11 mm (imágenes 203 y 243). Otro nódulo sólido subpleural de 8 mm en el segmento basal posterior del mismo lóbulo (imagen 210). Nódulos sólidos en el segmento basal lateral del lóbulo inferior izquierdo, uno de 9 mm y otro de 7 mm (imágenes 205 y 225). No se observa derrame pleural ni neumotórax. Adenopatía paracardíaca de hasta 10 mm en el eje menor. Corazón de tamaño normal. aorta ascendente aumentada de calibre, mide 42 mm. Placas de ateroma principalmente en el cayado y aorta descendente, algunas de ellas complejas, de contorno irregular. Aumento calibre del tronco de arteria pulmonar, mide hasta 33 mm. Linfonodos mediastínicos de del grupo paratraqueal derecho de hasta 8 mm. No se identifica linfonodos mediastínicos ni hiliares mayores de 10 mm. Esqueleto torácico sin lesiones traumáticas ni infiltrativas evidentes. Cambios degenerativos en la columna vertebral dorsal. Nódulo hipodenso en el lóbulo tiroideo izquierdo y otro en el lóbulo derecho.

Impresión diagnóstica:
Múltiples nódulos sólidos pulmonares bilaterales, compatibles con implantes secundarios. Adenopatía paracardíaca. Ateromatosis aorto-coronaria. Aumento calibre del tronco arterial pulmonar. Nódulos tiroideos.